HALLAZGOS: Árbol tráqueo-bronquial principal permeable. Pulmones bien insuflados. Extenso foco de condensación a nivel de los segmentos basales del lóbulo inferior izquierdo. No se observa derrame pleural. Grandes vasos mediastínicos de trayecto y calibre normal. No se observa linfonodos mediastínicos aumentados de tamaño. Corazón de tamaño normal.
IMPRESIÓN DIAGNÓSTICA: Foco de condensación basal izquierda compatible con neumonia.